Tomografía computada de tórax
Hallazgos: Tráquea y bronquios principales permeables, de calibre normal. Han aparecido áreas en vidrio esmerilado con distribución peribroncovascular bilaterales de predominio en el lóbulo superior derecho. No se identifican focos de condensación, nódulos sospechosos ni neumotórax. Persiste el derrame pleural bilateral moderado a derecha y leve a izquierda, este último de leve menor cuantía. Atelectasia parcial del lóbulo inferior derecho. Mínimo engrosamiento septal liso en el lóbulo inferior derecho. Corazón de tamaño normal. Mínimo derrame pericárdico. Grandes vasos mediastínicos de trayecto y calibre normal. Adenopatías subcarinales y en el hilio pulmonar derecho de hasta aproximadamente 22 mm. Esqueleto torácico sin lesiones infiltrativas ni traumáticas evidentes. Edema del tejido adiposo subcutáneo de la pared torácica.
Impresión: Derrame pleural moderado a derecha y leve a izquierda. Adenopatías subcarinales e hiliares derechas. Áreas en vidrio esmerilado peribroncovasculares con mayor compromiso del lóbulo superior derecho, puede ser de origen inflamatorio o congestivo. Mínimo derrame pericárdico.